TC DE TÓRAX
DESCRIPCIÓN DE HALLAZGOS: Vía aérea principal permeable. No se observa focos de condensación ni nódulos pulmonares sospechosos. Bandas atelectásicas bibasales. No se observa derrame pleural. Grandes vasos del mediastino permeables y de calibre conservado. Escasas placas de ateroma parietales aórticas. Troncos supraaórticos elongados. Corazón de tamaño normal. Calcificaciones coronarias. No se observa derrame pericárdico. Linfonodos mediastínicos de tamaño normal. Disminución de altura y esclerosis de la plataforma superior del cuerpo vertebral T5.
IMPRESIÓN: Atelectasias bibasales. Ateromatosis aortocoronaria. Fractura de aspecto degenerativo de cuerpo vertebral T5.